TC de tórax
Hallazgos: Múltiples fracturas costales en distintas etapas de consolidación. Fracturas por aplastamiento de cuerpos vertebrales T7, T8 y T10. En la porción lateral del décimo arco costal izquierdo se observa una lesión lítica expansiva de aspecto agresivo, otra lesión lítica que interrumpe la cortical en el manubrio esternal. Opacidades peribronquiales multilobares en vidrio esmerilado mayor a izquierda. Arbol tráqueo-bronquial principal permeable. Se observa pequeño contenido adherido a pared traqueal probablemente determinado por mucosidad. Focos de condensación bibasales, asociados a disminución de volumen y agrupamiento de estructuras vasculares y bronquiales. Banda apical derecha probablemente cicatricial. Grandes vasos mediastínicos de trayecto y calibre normal. Aorta elongada con placas de ateroma cálcicas. No se observa linfonodos mediastínicos aumentados de tamaño. Leve derrame pleural bilateral leve. Corazón aumentado de tamaño en forma global. En cortes abdominales se visualiza higado nodular, con atrofia del LD y crecimiento del caudado, presencia de líquido libre perihepatico y colaterales portosistemicas. Vena renal izquierda dilatada y levemente hiperdensa. Extenso edema del tejido celular subcutáneo.
Impresión: Multiples fracturas costales y de cuerpos vertebrales, asociadas a algunas lesiones óseas de aspecto agresivo. Dentro del diagnóstico diferencial considerar mieloma múltiple o bien implantes secundarios. Múltiples opacidades pulmonares peribronquiales sugerente de proceso inflamatorio-infeccioso. Hallazgos de daño hepático crónico. Hallazgos descritos en vena renal izquierda podrían estar en contexto de trombosis, para mejor caracterización se sugiere estudio con ecotomografía doppler-color. Cardiomegalia. Ateromatosis aórtica.